Informe de TC de tórax

Hallazgos:
Tráquea y bronquios principales permeables. Grandes vasos mediastínicos de trayecto y calibre normal. Pulmones sin imágenes de condensación. Nódulo pulmonar sólido de 5 mm de diámetro en el segmento apicoposterior del LSI (imagen 33). No se observa derrame pleural. No se observa linfonodos mediastínicos aumentados de tamaño. Corazón de tamaño normal. Fractura de la plataforma inferior del cuerpo vertebral D12.

Impresión diagnóstica:
Pequeño nódulo pulmonar izqueirdo de naturaleza indeterminada. Fractura de la plataforma inferior de D12